INFORME DE TC DE TÓRAX

HALLAZGOS:
Estudio realizado en tomógrafo computado de 128 canales, con gatillado electrocardiográfico en aorta torácica, y adquisición en fase angiográfica. Se obtienen imágenes de calidad diagnóstica. AORTA TORACICA Grado de calcificación : Válvula aortica: presenta rafe entre los velos coronarios derecho e izquierdo, funcionalmente bicúspide, con calcificación moderada. Aorta ascendente: Calcificación moderada, con placas hipodensas parcialmente calcificadas. Placas hipodensas parcialmente calcificadas en aorta descendente, con algunas de ellas que muestran superficie irregular. Mediciones de raíz aortica Anillo valvular aórtico Diámetro máx. 2,48 mm Diámetro min. 1,85 mm Área de anillo 3,71 cm 2 Perímetro: 7,14 cm Raíz aortica y aorta ascendente Senos de Valsalva 33,9 mm Diámetro min unión sino-tubular 26,6 mm Diámetro máximo aorta ascendente 30,8 mm Tronco coronario izq-anillo: 11,6 mm Coronaria derecha -anillo : 15,9 mm Proyección de trabajo LAO: 7 ; CAUD: 7° ILIACAS DERECHO IZQUIERDO Diam min Calcio Tortuosidad Diam min Calcio Tortuosidad Ostium iliaca común 8,3 mm Moderado No 8,1 moderada No Iliaca común 8,2 mm moderada No 7,9 moderada No Iliaca externa 6,3 mm leve No 6,2 leve No Femoral común 6,3 mm Leve No 6,3 Leve No VASOS SUPRA-AORTICOS: Placas ateromatosas hipodensas parcialmente calcificadas en vasos supraaórticos, que no determinan estenosis significativas. AORTA ABDOMINAL: Diam max 17,2 mm Diam min 13,7 mm Grado de calcio: severo . Placas ateromatosas hipodensa parcialmente calcificadas, que no determinan estenosis significativa. Estenosis de ramas abdominales: no OTROS HALLAZGOS: Hipertrofia ventricular izquierda. En eje de 3 cámaras la pared septal mide hasta 15 mm y la pared lateral 10mm. Extensa calcificación de arterias coronarias. Tronco de la arteria pulmonar mide 20 mm. Signos de enfermedad de vía aérea y leve enfisema centrolobulillar. Colelitiasis. Esteatosis hepática. Quiste simple renal izquierdo.

IMPRESIÓN:
Esclerosis cálcica valvular aórtica. Aorta bicúspide. Accesos vasculares iliofemorales de amplitud suficiente. Ateromatosis aortocoronaria. Enfisema pulmonar.